Tomografía computada de tórax
Descripción de hallazgos: Tráquea y bronquios principales permeables. Secreciones traqueales. Extenso derrame pleural derecho, con densidad de agua y sin signos de loculación, determina atelectasia de gran parte del pulmón de este lado y desplaza las estructuras del mediastino hacia contralateral. Leve a moderado derrame pleural izquierdo, también con densidad de agua. Focos de vidrio esmerilado periféricos en el lóbulo superior izquierdo. Leve enfisema pulmonar paraseptal. Grandes vasos mediastínicos permeables y de calibre normal. Corazón de tamaño normal. No se observa derrame pericárdico. Tampoco se observaron adenopatías. Ginecomastia bilateral. Sin lesiones óseas de carácter agresivo.
Impresión diagnóstica: Extenso derrame pleural derecho y moderado izquierdo. Focos de vidrio esmerilado en el lóbulo superior izquierdo, que puede ser de origen inflamatorio.